Informe de TC de tórax

Hallazgos:
Árbol tráqueo-bronquial principal permeable. Grandes vasos mediastínicos de trayecto y calibre normal. Pulmones bien insuflados. En el lóbulo inferior derecho se observa una condensación irregular de 8.8 cm x 7 cm, con cavitación central y nódulos satélites de hasta 7 mm en el mismo segmento y engrosamiento septal asociado. Contacta ampliamente la pleura, sin poder identificar una zona clara de infiltración costal o pleural, encontrándose a más de 2 cm de la carina. Múltiples nódulos pulmonares distribuidos en todos los lóbulos pulmonares mayora a derecha, de hasta 7 mm. No se observa derrame pleural. Adenopatías mediastínicas de centro hipodenso y captación de contraste periférico en región subcarinal, paratraqueales inferiores izquierdas, y en ambos hilios mayor a derecha, de hasta 37 mm. En cortes tomográficos de abdomen se observa nodulación de suprarrenal izquierda de hasta 34 mm. Corazón de tamaño normal. Aplastamiento vertebral de T4.

Impresión diagnóstica:
Condensación cavitada asociada a nódulos pulmonares, adenopatías y nódulo suprarrenal izquierdo compatible con neoplasia primaria pulmonar metastásica. Aplastamiento vertebral de T4. Enfisema paraseptal y centroacinar escaso.